DESCRIPCIÓN DE HALLAZGOS: Árbol traqueo-bronquial principal permeable. Leve engrosamiento bronquial bilateral. No se observan focos de condensación. No se han agregado nódulos pulmonares sospechosos. Pequeñas osificaciones dendritiformes bibasales en lóbulos inferiores y lingula, sin cambios respecto a estudio previo. Trazas de enfisema centrolobulillar y mínimo paraseptal. Superficies pleurales y pericárdica sin alteraciones. Corazón de tamaño normal. Grandes vasos mediastínicos de calibre conservado. Falta de representación de la vena yugular interna derecha, sugerente de trombosis crónica. No se observan linfonodos mediastínicos mayores de 10 mm. Lesión sólida de 63 mm con densidad de tejido adiposo, fusiforme y bien delimitada, ubicada en el plano muscular de la pared torácica posterolateral derecha, sugerente lesión de estirpe lipomatosa, sin cambios. Esqueleto torácico sin observan lesiones traumáticas ni destructivas evidentes.
IMPRESIÓN: Control Ca de recto, sin signos de diseminación torácica. Resto sin cambios.